TC de tórax

Descripción de hallazgos:
Persiste nódulos pulmonares bilaterales. Un nódulo en segmento anterior del lóbulo superior derecho mide 7 mm versus 3. 5 mm estudio previo (imagen 42). El resto de nódulos visibles en su mayoría Ha disminuido de tamaño, a modo de ejemplo un nódulo basal posterior del lóbulo inferior derecho. Actualmente es una opacidad lineal de 5 mm vs 14 mm en estudio previo (imagen 93) no observo lesiones pulmonares nuevas. En mediastino no se demostró adenopatías. Corazón y grandes vasos del mediastino de calibre y trayecto normal. Reservorio en pared torácica superior izquierda con extremo distal del catéter en vena cava superior. No observo lesiones óseas de tipo destructivas.

Impresión diagnóstica:
Nódulos pulmonares que respecto al estudio previo presentan un comportamiento diverso, la mayoría ha disminuido de tamaño, mientras un nódulo en el lóbulo superior derecho ha aumentado de tamaño.